Informe de TC de tórax
Descripción de hallazgos: Árbol traqueo-bronquial principal permeable. Foco de condensación en la región central del lóbulo superior izquierdo con extensión a la língula y principalmente hacia el segmento apicoposterior, de mayor tamaño que en estudio previo, también han aumentado los nódulos satélite centrolobulillares de dicho lóbulo y han aparecido algunos nódulos y opacidades en vidrio esmerilado peribroncovasculares en el lóbulo inferior izquierdo, principalmente en el segmento superior. Ha aparecido un nódulo de 5 mm en el segmento medial del lóbulo medio. Otros nodulillos pulmonares derechos menores de 5 mm, de similar tamaño. No ha aparecido derrame pleural. Corazón de tamaño normal. Pericardio sin alteraciones. Grandes vasos mediastínicos de calibre conservado. Linfonodos mediastínicos de similar tamaño, el mayor subaórtico de 10 mm. Esqueleto torácico sin lesiones de aspecto agresivo. Leve aumento difuso de tamaño de la glándula tiroides. Numerosas adenopatías retroperitoneales.
Impresión: Aumento del compromiso pulmonar izquierdo. Aparición de pequeño nódulo pulmonar del lóbulo medio, de naturaleza indeterminada. Bocio leve.